HALLAZGOS:
Árbol traqueo-bronquial principal permeable. Leve engrosamiento bronquial difuso. Escasas secreciones en la tráquea Hiperinsuflación pulmonar. Severo enfisema paraseptal y centrolobulillar de predominio en ambos lóbulos superiores, sin variaciones significativas con respecto a estudios previos. No se observan imágenes de condensación ni nódulos mayores de 5 mm. Los cortes en espiración no revelan cambios significativos. Se han resuelto las opacidades inflamatorios peribronquiales descritas previamente. Superficies pleurales y pericardio sin alteraciones. Corazón de tamaño normal. Escasas placas de calcio en el territorio coronario izquierdo. Grandes vasos mediastínicos de trayecto y calibre normales. Algunas placas de calcio en el arco aórtico y vasos supraaórticos. El tronco de la arteria pulmonar mide 26 mm. Linfonodos mediastínicos e hiliares de tamaño normal. Esqueleto torácico sin lesiones de aspecto agresivo. Hemangioma del cuerpo vertebral de T5. Cambios degenerativos intervertebrales multisegmentarios y leve aplastamiento del cuerpo vertebral de T7, T8 y L1, esta última no presente en estudio previo y de mayor cuantía que los otros aplastamientos vertebrales. Fractura de la segunda costilla izquierda con signos de consolidación.

IMPRESIÓN:
Severo enfisema de predominio en lóbulos superiores, sin variaciones significativas. Aterosclerosis aórtica y coronaria.